TC de tórax

Antecedentes:
Fibrosis pulmonar autoinmune con empeoramiento de síntomas hace un mes.

Descripción de hallazgos:
Vía aérea principal permeable. Cambios fibróticos pulmonares bilaterales, caracterizados por en extensas áreas de panal de predominio en lóbulos inferiores y LSI, bronquiectasias y bronquiolectasias por tracción y algunas opacidades en vidrio esmerilado. Foco de relleno alveolar mal delimitado peribroncovascular en el segmento posterior de LSD asociado a opacidades en vidrio esmerilado de distribución en parche en los lóbulos superiores y densidades nodulares centrolobulillares en el segmento lateral del LM. No se observa nódulos pulmonares sospechosos. No se observa derrame pleural. Aumento de calibre del tronco de la arteria pulmonar hasta 36 mm, así como de sus ramas principales. Aumento de tamaño de las cámaras cardíacas derechas. Aorta torácica permeable, con calcificaciones parietales. Dilatación de arterias bronquiales hasta 3 mm. Linfonodos mediastínicos menores de 10 mm. Algunos linfonodos hiliares derechos de hasta 7 mm. Linfonodos cervicales inferiores y retropectorales bilaterales levemente aumentados de tamaño. Esqueleto torácico sin lesiones destructivas.

Impresión diagnóstica:
Enfermedad pulmonar difusa con fibrosis, con patrón consistente con UIP. Focos de relleno alveolar y opacidades en vidrio esmerilado bilaterales, mayores a derecha, que pueden ser de origen inflamatorio - infeccioso. Signos de hipertensión pulmonar. Linfonodos cervicales inferiores, retropectorales e hiliares derechos levemente aumentados de tamaño.